TOMOGRAFÍA COMPUTADA DE TÓRAX

HALLAZGOS:
Tráquea y bronquios principales permeables. Pulmones expandidos, no observo imágenes de condensación o nódulos sospechosos. No observo compromiso intersticial. No hay derrame pleural ni neumotórax. Corazón de tamaño normal. Gruesos vasos venosos colaterales porto-sistémicos peri-esofágicos.

IMPRESIÓN:
Sin evidencias de diseminación neoplásica torácica.